TC de tórax

Descripción de hallazgos:
Árbol traqueobronquial principal permeable. Escasa dilatación cilíndrica de bronquios subsegmentarios en lóbulo medio con impactación mucosa. No observo signos de fibrosis pulmonar . Escasas opacidades centrolobulillares agrupadas en la língula, y lóbulo superior derecho. Nódulo pulmonar de 4 mm en lóbulo superior derecho (imagen 95). La adquisición en espiración nuestro algunas áreas de atrapamiento aéreo especialmente en ambos lóbulos inferiores. Corazón y vasos mediastínicos de calibre y trayecto normal. No hay adenopatías hiliares ni mediastínicas, no se demostró derrame pleural ni pericárdico. Fractura con consolidación parcial del sexto arco costal posterior izquierdo.

Impresión:
Hallazgos sugerente de una alteración de la vía aérea, con algunas dilataciones bronquiectásicas en lóbulo medio, impactación mucosa, escasos focos de bronquiolitis exudativa y focos de atrapamiento aéreo especialmente hacia lóbulos inferiores. Nódulo pulmonar de naturaleza indeterminada. Fractura costal izquierda no reciente.